TC de tórax
Descripción de hallazgos: Tráquea y bronquios principales permeables. Parénquima pulmonar poco insuflados, presenta atelectasia subsegmentaria en ambas bases. Enfisema pulmonar severo de distribución preferente centrolobulillar, bullas subpleurales en lóbulos superiores. No observo imágenes de condensación. Corazón y vasos mediastínicos de calibre conservado, ateromatosis cálcica de la aorta, arterias coronarias y troncos supraaórticos. No observo adenopatías hiliares ni mediastínicas. Leve hipertrofia de arterias bronquiales. Presencia de varices esofágicas en tercio inferior.
Impresión: Enfisema pulmonar. Varices esofágicas. Ateromatosis aórtica y coronaria. Fenómenos atelectásicos en ambas bases pulmonares.